INFORME DE TC DE TÓRAX
HALLAZGOS: Árbol tráqueo-bronquial principal permeable. Grandes vasos mediastínicos de trayecto y calibre normal. En el segmento posterior del lobulo superior derecho se observa impactación mucosa de bronquios subsegmentarios y un grupo de densidades centrolobulillares sugerentes de bronquiolitis infecciosa. Superficies pleurales normales, sin derrame. No se observan linfonodos hiliares o mediastínicos aumentados de tamaño. Corazón de tamaño normal. Catéter de quimioterapia con extremo en vena cava superior.
IMPRESIÓN: Examen sin hallazgos sugerentes de diseminación secundaria intratorácica. Signos sugerentes de bronquiolitis infecciosa en el lobulo superior derecho.